Antecedentes:
Obs. tromboembolismo pulmonar.

Descripción de hallazgos:
Examen técnicamente adecuado, con buena opacificación de la arteria pulmonar y sus ramas. No se observan defectos de llene en el árbol arterial pulmonar compatibles con trombos. Diámetro del tronco de la arteria pulmonar, mide 30 mm. Leve cardiomegalia a expensas de crecimiento de cámaras derechas. Leve derrame pericárdico. Grandes vasos mediastínicos sin alteraciones. Linfonodos mediastínicos para-aórticos de hasta 8 mm, sin cambios. Derrame pleural laminar izquierdo, con atelectasia subsegmentarias basales ipsilaterales. Árbol traqueo-bronquial principal permeable. Áreas de retículo en zonas declive que puede estar dado por fenómenos hipoventilatorios. Esqueleto torácico sin lesiones. Nódulo tiroideo derecho de 7 mm, sin cambios.

Impresión diagnóstica:
Examen sin evidencias de tromboembolismo pulmonar. Derrame pleural laminar izquierdo, con atelectasia subsegmentarias basales ipsilaterales. Leve cardiomegalia y calibre límite de arteria pulmonar asociados a leve derrame pericardico. Evaluar con ecocardiografia.